TC de tórax

Hallazgos:
Lobectomía superior izquierda. Derrame pleural izquierdo de cuantía importante. Por su distribución impresiona loculado. Presenta burbujas de gas en zonas no gravitatoria dependiente. Dos tubos de drenaje pleural a izquierda, uno apical en el espacio post neumonectomía, con su extremo distal contactando el mediastino y el otro basal, con su extremo distal en situación posterobasal, en relación al derrame pleural. Leve derrame pleural derecho. En el lóbulo superior derecho han aparecido focos de aumento de la densidad en vidrio esmerilado Persisten las imágenes de enfisema paraseptal asociado a elementos de fibrosis en el ápice pulmonar derecho y en el lóbulo inferior derecho. Linfonodos mediastínicos discretamente aumentados de tamaño. Cavidades cardíacas dentro de límites normales. Leve derrame pericárdico.

Impresión:
Derrame pleural izquierdo loculado. Opacidades focales en el lobulo superior derecho de aparicion reciente, posiblemente de naturaleza infecciosa.